Antecedentes clínicos: Hallazgo de lesión mediastínica incidental en Angiotac de cerebro y cuello.
Hallazgos: Tráquea y bronquios permeables. No se observan focos de condensación o nódulos mayores de 5 mm. Opacidades hipoventilatorias posteriores bilaterales. Superficies pleurales normales. Aorta torácica y arteria pulmonar de calibre conservado. Placas de ateroma en la pared aórtica. Corazón de tamaño normal. En el mediastino posterior, a la altura del cayado de la vena ácigos se observa una lesión ovalada, bien delimitada de 30 mm de diámetro mayor, con una pequeña calcificación lineal periférica, densidad intermedia, homogénea y que no presenta realce con el medio de contraste. Esta lesión es de contornos bien definidos, contacta con la vena ácigos y el cuerpo vertebral, sin evidencia de invasión. El tejido adiposo adyacente de aspecto tomográfico normal. Linfonodos hiliares y mediastínicos sin alteraciones. Estructura ósea es sin lesiones destructivas o infiltrativas.
Impresión: Lesión quística de mediastino posterior de aspecto no agresivo. Aterosclerosis aórtica.